TC DE TÓRAX
HALLAZGOS: Vía aérea principal permeable. Dilatación traqueal focal de la pared posterior en su tercio medio de hasta 30 mm. Banda atelectásica basal izquierda. No se observan imágenes de condensación ni nódulos sospechosos. No se identifica derrame pleural ni pericárdico. Corazón de tamaño normal. Grandes vasos mediastínicos permeables, de calibre normal. El tronco arteria pulmonar mide 27 mm. En particular, no se identifica defectos de llene categóricos en la circulación arterial pulmonar en este estudio no dirigido. No se aprecian linfonodos mediastínicos aumentado de tamaño. No se observa lesiones óseas de aspecto infiltrativo Nódulo tiroideo hipodenso de 18 mm en el lóbulo derecho.
IMPRESIÓN: Nódulo tiroideo derecho.